ANTECEDENTES CLÍNICOS: CA de recto operado. Nódulos pulmonares.
DESCRIPCIÓN DE HALLAZGOS: Pequeños nódulos pulmonares, sin cambios al comparar con estudio previo. No se observan focos de condensación. Superficies pleurales normales, sin derrame. Corazón y grandes vasos sin cambios. No se observan adenopatías hiliares o mediastínicas. No se identifican lesiones óseas.
IMPRESIÓN: Pequeños nódulos pulmonares derechos estables.